TOMOGRAFÍA COMPUTADA DE TÓRAX

DESCRIPCIÓN DE HALLAZGOS:
Árbol tráqueo-bronquial principal permeable. Grandes vasos mediastínicos de trayecto y calibre normal. Remanente intratorácico del lóbulo tiroideo izquierdo (mediastino anterior), de aproximadamente 2,6 cm en el eje mayor, con imágenes nodulares hipodensas en su espesor. Nódulo de 2 mm paracisural en el segmento superior del lobulo inferior izquierdo. Nódulo periférico de 3 mm en el segmento superior del lobulo inferior derecho. Nódulo de 2 mm en el segmento lateral del lobulo medio. No se observa derrame pleural. Linfonodo aortopulmonar de 9 mm de diâmetro. Linfonodo precarinal de 8 mm de diâmetro. Corazón de tamaño normal.

IMPRESIÓN:
Nodulos pulmonares de naturaleza indeterminada. Remanente intratorácico del lobulo tiroídeo izquierdo.